Hallazgos: Vía aérea principal permeable. No se observa focos de condensación. Nódulos pulmonares sólidos bilaterales de distribución aleatoria, pequeños, no mayores de 6 mm, en número mayor a 10, algunos calcificados. Leve derrame pleural bilateral. Gran nódulo tiroideo derecho densamente calcificado que se insinúa al mediastino superior, de 27 mm. Grandes vasos mediastínicos de calibre normal. Calcificaciones parietales aórticas. Corazón de tamaño normal. Calcificaciones coronarias y en los velos de válvula aórtica. No se observa derrame pericárdico. Tampoco adenopatías mediastínicas. Sin lesiones óseas de carácter agresivo.
Impresión: Pequeños nódulos pulmonares bilaterales de naturaleza indeterminada, por su número pueden corresponder a implantes secundarios. Leve derrame pleural bilateral. Nódulo tiroideo derecho. Ateromatosis aortocoronaria.